Tomografía computada de tórax

Descripción de hallazgos:
Tronco de la arteria pulmonar de calibre normal. Ramas principales, e intrapulmonares de arteria pulmonar son permeables, no observo evidencia de tromboembolismo. Corazón de tamaño global conservado, sin dilatación del VD. Ganglios calcificados en hilio pulmonar derecho, y región subcarinal de aspecto residual. Vía aérea central permeable. Opacidades pulmonares prácticamente difusas en vidrio esmerilado, engrosamiento liso de los septos interlobulillares y las cisuras. Pequeña consolidación nodular en lóbulo superior derecho. Enfisema pulmonar de carácter leve. Aorta torácica de calibre normal, con ateromatosis parcialmente calcificada de sus paredes. Mínima calcificación coronaria.

Impresión diagnóstica:
Examen negativo para tromboembolismo pulmonar. Opacidades pulmonares, en el contexto consistentes con neumonía viral, aunque el patrón es indeterminado para COVID 19. Ateromatosis aortica.